Informe de TC de tórax

Hallazgos:
Árbol tráqueo-bronquial principal permeable. Grandes vasos mediastínicos de trayecto y calibre normal. Corazón de tamaño normal. Leve cantidad de líquido pericárdico sin cambios respecto a exámenes previos desde el año 2010. Pulmones bien insuflados, sin sombras de condensación. Nódulo calcificado de 2 mm en el segmento superior del lóbulo inferior izquierdo, sin cambios con examen anterior. No se observa derrame pleural. No se observa linfonodos mediastínicos aumentados de tamaño. Pequeña hernia diafragmática posterior bilateral, con contenido adiposo.

Impresión diagnóstica:
Examen sin hallazgos significativos.